Tomografía computada de tórax
Antecedentes clínicos: Colangiocarcinoma. TVP. Obs tromboembolismo pulmonar.
Hallazgos: En el territorio vascular pulmonar no se observan defectos de llene que sugieran trombos. Tronco de la arteria pulmonar de calibre conservado, mide 22 mm. Corazón de tamaño normal. La relación VD - VI es menor de 1. Aorta torácica de trayecto y calibre conservado. No se observan adenopatías hiliares o mediastínicas. Tráquea y bronquios permeables. Bandas atelectásicas basales posteriores bilaterales. No se observan focos de condensación. Nódulo de 4 mm adyacente a la cisura mayor derecha (imagen 160), de contorno bien delimitado y homogéneo. Foco de vidrio esmerilado peribronquial en el segmento anterior del lóbulo superior derecho, posiblemente inflamatorio. No se observa derrame pleural. Estructura ósea sin lesiones destructivas o infiltrativas.
Impresión: Examen sin hallazgos sugerentes tromboembolismo pulmonar. Nódulo pulmonar derecho inespecífico. Pequeño foco de vidrio esmerilado peribronquial en el lóbulo superior derecho, posiblemente inflamatorio.